Tomografía computada de tórax

Descripción de hallazgos:
Artefacto por movimiento respiratorio y adquisición en espiración, que disminuye la calidad de imagen. Vía aérea principal permeable. Engrosamiento de las paredes bronquiales y colapso parcial de la tráquea distal y del origen del bronquio lobar inferior izquierdo, que puede traducir algún grado de malacia. Enfisema paraseptal sustancial, con bulas hasta 3 cm mm en el lóbulo superior izquierdo. Retículo periférico bibasal con algunas bronquiolectasias por tracción. Focos de relleno alveolar parcheados en el lóbulo medio. No se observa derrame pleural ni nódulos pulmonares de carácter sospechoso. Grandes vasos mediastínicos permeables y de calibre normal. Placas de ateroma parcialmente calcificadas parietales aórticas. Corazón de tamaño normal, no se observó derrame pericárdico. Muy pequeña hernia hiatal por deslizamiento. Linfonodo retrotraqueal de 8 mm. Sin lesiones óseas de carácter agresivo. Leve engrosamiento del plano cutáneo de la pared abdominal en el epigastrio, inespecífico.

Impresión diagnóstica:
Focos de condensación del lóbulo medio, que pueden ser de origen inflamatorio - infeccioso. Enfisema pulmonar y signos de enfermedad pulmonar intersticial. Ateromatosis aórtica. Pequeña hernia hiatal.